TC de tórax

Descripción de hallazgos:
Árbol traqueo-bronquial principal permeable. Áreas parcheadas difusas de vidrio esmerilado de predominio periférico y basal, de morfología redondeada Focos de condesación periféria en los segmentos basales de ambos lóbulos inferiores, con leve respeto subpleural. Atelectasias subsegmentaria en ambos lóbulos inferiores. Mínima cantidad de enfisema centroacinar a izquierda. No se identifican nódulos sospechosos. Superficies pleurales y pericardio sin alteraciones. Corazón de tamaño normal. Grandes vasos mediastínicos de trayecto y calibre normales. No identifico linfonodos mediastínicos mayores 10 mm. Esqueleto torácico sin lesiones de aspecto agresivo.

Impresión:
Hallazgos considerados típicos de neumonía COVID 19. Leve enfisema pulmonar.